INFORME DE TC DE TÓRAX

DESCRIPCIÓN DE HALLAZGOS:
Árbol traqueo - bronquial principal permeable. Mínima dilatación bronquial bilateral. Nódulo subsólido en el segmento apical del lóbulo superior derecho de 4 mm, sin cambios respecto a el estudio previo (imagen 116, serie 1). Incurvación broncovascular y material de sutura en el lóbulo inferior izquierdo. No se observa focos de condensación ni otros nódulos. No se observa derrame pleural ni pericárdico. Corazón de tamaño normal. Aorta y arteria pulmonar de calibre y trayecto conservado. No se observa linfonodos mediastínicos aumentados de tamaño. Reservorio de quimioterapia en región pectoral izquierda, con extremo distal en vena cava superior. Estructuras óseas visibles de adecuada morfología y densidad, no se observa lesiones óseas infiltrativas.

IMPRESIÓN:
Pequeño nódulo pulmonar derecho, sin cambios respecto a examen anterior. Cambios postquirúrgicos de metastasectomía en el lóbulo inferior izquierdo.